TC de tórax
Hallazgos: Vía aérea principal permeable. Foco condensación que compromete los segmentos posterior y apical del lóbulo superior derecho, de márgenes mal definidos, abomba la cisura mayor. Otro foco de condensación y atelectasia en el lóbulo medio y focos de relleno alveolar pequeños periféricos en el segmento apicoposterior del lóbulo superior izquierdo y basal anterior del lóbulo inferior derecho. E l foco de lóbulo superior izquierdo se acompaña de engrosamiento bronquial y septal, impactaciones mucosas y nódulos centrolobulillares. Nódulos centrolobulillares, algunos con distribución en “árbol en brote” en el segmento superior del lóbulo inferior derecho, asociados a impactaciones mucosas de la vía aérea distal. Leve derrame pleural bilateral. Dilatación del tronco de la arteria pulmonar, mide 33 mm. Extensas placas de ateroma parcialmente calcificadas aórticas y en troncos supraaórticos. Pequeña dilatación sacular lateral izquierda en el arco aórtico. Leve dilatación de arterias bronquiales superiores desde la aorta descendente, tanto 3 mm. Corazón aumentado de tamaño de forma global. Aumento de grosor de las paredes del ventrículo izquierdo hasta 11 mm. Calcificaciones coronarias. No se observa derrame pericárdico. Linfonodos mediastínicos paratraqueales superiores bilaterales e inferiores derechos e hiliares derechos de hasta 11 mm. Signos de tiroidectomía parcial izquierda. Esqueleto torácico sin lesiones de aspecto agresivo.
Impresión diagnóstica: Focos de condensación bilaterales, con mayor compromiso del lóbulo superior derecho. Signos de bronquiolitis infecciosa bilateral. Leve derrame pleural bilateral. Cardiomegalia. Hipertrofia ventricular izquierda. Ateromatosis aortocoronaria. Pequeño aneurisma sacular del arco aórtico. Dilatación de la arteria pulmonar. Adenopatías mediastínicas bilaterales e hiliares derechas. Leve dilatación de arterias bronquiales.